INFORME DE TC DE TÓRAX

DESCRIPCIÓN DE HALLAZGOS:
Árbol traqueo-bronquial principal permeable. Bronquios para segmentos basal posterior y basal lateral del lóbulo inferior izquierdo, se encuentran amputados y con contenido hipodenso. Severo enfisema de predominio centrolobulillar bilateral. No se observa imágenes de condensación. Opacidad nodular de 8 mm en el segmento medial del lóbulo medio, sin cambios (imagen 160). Otros pequeños nódulos pulmonares bilaterales de menos de 4 mm, descritos en examen previo, en su mayoría no presentan cambios y otros han desaparecido. No se observa derrame pleural ni pericárdico. Corazón de tamaño normal, con engrosamiento de la pared ventricular izquierda. Ateromatosis coronaria. Grandes vasos mediastínicos de calibre y trayecto normales. Ateromatosis aortica y de vasos supraaórticos. Linfonodos hiliares derechos de hasta 11 mm, similares a estudio previo. Nódulos tiroideos hipodensos bilaterales. Nódulo calcificado tiroideo derecho. Reservorio de quimioterapia en pared torácica derecha con extremo distal de catéter en vena cava superior. Lesión quística 48 mm en el tejido celular subcutáneo de la región cervicodorsal posterior izquierda, a nivel de C7 , sin alteraciones del tejido circundante. Fractura de la plataforma vertebral superior del cuerpo vertebral T12. No se observan otras lesiones traumáticas ni infiltrativas.

IMPRESIÓN:
Nódulos pulmonares bilaterales, de naturaleza indeterminada, sin cambios significativos. Severo enfisema pulmonar. Ateromatosis cálcica de la aorta, coronarias y de vasos supraaórticos. Nódulos tiroideos. Fractura de cuerpo vertebral de T12. Signos de obstrucción bronquial segmentaria y subsegmentaria por secreciones del lóbulo inferior izquierdo. Lesión quística subcutánea cervical posterior izquierda.